TC DE TÓRAX
HALLAZGOS: Árbol traqueobronquial principal permeable. Engrosamiento parietal bronquial difuso. Han aparecido numerosos pequeños focos de condensación y en vidrio esmerilado, algunos de morfología redondeada, de distribución predominantemente periférica y comprometiendo todos los lóbulos pulmonares. Atelectasia parcial de los segmentos basales de los lóbulos inferiores. Leve derrame pleural bilateral, mayor a derecha, de menor cuantía que en estudio previo. Escasos septos interlobulillares engrosados. Corazón con dilatación de la aurícula izquierda. No se observa derrame pericárdico. Calcificaciones de arterias coronarias. Cambios quirúrgicos de revascularización miocárdica. Calcificaciones parietales aórticas y de vasos supraaórticos. Dilatación del tronco de la arteria pulmonar, mide 41 mm de diámetro. Catéter venoso central periférico derecho con extremo distal en vena cava superior. Marcapasos en región pectoral izquierda, con extremos de electrodos en VD y a través del seno coronario en VI. Linfonodos mediastínicos paratraqueales superiores e inferiores derechos de hasta 15 mm, sin cambios. Esqueleto torácico sin lesiones infiltrativas evidentes. Alambres de esternotomía alineados. Fractura del 7mo arco costal izquierdo, con signos de consolidación en evolución.
IMPRESIÓN DIAGNÓSTICA: Hallazgos tomográficos de neumonía multifocal con patrón tipico para neumonía por COVID-19. Leve derrame pleural bilateral, de menor cuantía. Signos de hipertensión pulmonar. Dilatación de aurícula izquierda. Ateromatosis aortocoronaria.